DESCRIPCIÓN DE HALLAZGOS: Arbol traqueobronquial principal permeable, con algunas áreas de estenosis de bronquios segmentarios y ocupación distal de bronquios subsegmentarios en lóbulo superior izquierdo. Persiste masa del lóbulo superior izquierdo que se extiende adyacente al arco aórtico hilio pulmonar invade parte del mediastino. Retracción del parénquima pulmonar adyacente a la lesión. La masa impresiona estable con respecto a examen previo. Persiste nódulo en vidrio esmerilado de 4 mm en lóbulo medio, estable con respecto a examen previo. El tronco de la arteria pulmonar mide 22 mm. Aorta ascendente mide 31 mm. Como variante anatómica se identifica arteria subclavia izquierda de curso retroesofágico. Corazón de tamaño normal. Moderado derrame pericárdico. Ascenso del hemidiafragma izquierdo por parálisis frenica. Catéter venoso subclavio izquierdo con extremo distal en vena cava superior.
IMPRESIÓN: Masa pulmonar izquierda de aspecto estable con respecto a examen previo, asociado a retracción pulmonar del lóbulo superior ipsilateral. Nódulo pulmonar derecho, estable con respecto a examen previo. Derrame pericárdico leve, sin cambios.